Tomografía computada de tórax

Hallazgos:
Vía aérea principal permeable. Secreciones en el lumen de la tráquea y bronquio fuente derecho. Engrosamiento difuso de las paredes bronquiales. Moderado a severo enfisema pulmonar centrolobulillar y paraseptal. Compromiso intersticial pulmonar bilateral caracterizado por engrosamiento septal, retículo intralobulillar y bronquiolectasias por tracción, de predominio periférico y en lóbulos inferiores, sin panalización como rasgo predominante. Se asocia a vidrio esmerilado difuso, también mayor en los lóbulos inferiores. No se observa focos de condensación. No se identifica nódulos pulmonares sospechosos. Engrosamiento pleural difuso bilateral, con placas pleurales con extensas calcificaciones, que comprometen la pleura mediastínica y la pleura diafragmática, mayor a derecha. No se identifica derrame pleural. Grandes vasos mediastínicos de calibre conservado. Extensas calcificaciones parietales aórticas y en troncos supraaórticos. Dilatación de la aorta abdominal infrarrenal hasta 31 mm. Corazón de tamaño conservado. Calcificaciones coronarias. No se observa derrame pericárdico. Linfonodos mediastínicos paratraqueales inferiores derechos, subcarinales e hiliares izquierdos aumentados de tamaño hasta 18 mm, sin cambios respecto a examen previo. No se identifica lesiones óseas traumáticas destructivas.

Impresión:
Enfisema pulmonar asociado a fibrosis. Vidrio esmerilado pulmonar bilateral, que puede corresponder a hemorragia alveolar o a compromiso inflamatorio. Signos de enfermedad pleural relacionada a asbesto. Ateromatosis aortocoronaria. Adenopatías mediastínicas.